Informe de TC de tórax
Hallazgos: Examen técnicamente adecuado, con buena opacificación de la arteria pulmonar y sus ramas. No se observan defectos de llene en el árbol arterial pulmonar compatibles con trombos. Tronco de la arteria pulmonar de 27 mm de diámetro. Cámaras cardiacas de tamaño conservado, con relación VD/VI < 1. Ateromatosis de las arterias coronarias. No se observa derrame pericárdico Grandes vasos mediastínicos de trayecto calibre habitual. Placas de ateroma cálcicas en el arco aórtico y aorta descendente. Gruesas calcificacies en la pleura diafragmática derecha. Linfonodo prominente de 10 mm el eje corto en el grupo cervical VI. No se observan linfonodos mediastínicos aumentados de tamaño. Árbol traqueo-bronquial principal permeable. Impactaciones mucosas en bronquiolos subsegmentarios en ambos campos pulmonares. Engrosamientos de las paredes bronquiales de predominio en lóbulos inferiores. No se observa imágenes de condensación. N pequeños nódulos centrolobulillares en ambos lóbulos superiores. Bandas atelectásicas subsegmentaria en la língula y lóbulo medio. Esqueleto torácico sin lesiones infiltrativas. Cambios degenerativos multisegmentarios de la columna dorsolumbar. Signos de daño hepático crónico. Colelitiasis. Lesión de aspecto quístico renal derecha de 25 mm.
Impresión: Examen sin evidencias de tromboembolismo pulmonar. Impactaciones mucosas, engrosamiento peribronquial y nódulos centrolobulillares de ambos lóbulos superiores, como signos de enfermedad de la vía aérea pequeña. Calcificaciones gruesas en la pleura diafragmática derecha, que puede estar en contexto de enfermedad pleural por exposición a asbesto. Daño hepático crónico. Colelitiasis.